Descripción de hallazgos:
Árbol traqueo-bronquial principal permeable. Pulmones adecuadamente insuflados, sin imágenes de condensación. Pequeño nódulo de 4 mm. en el segmento ápicoposterior del lóbulo superior izquierdo. Leve derrame pleural bilateral con discreta atelectasia pasiva de ambas bases pulmonares. Bandas atelectásicas bi basales. Corazón de tamaño normal. Grandes vasos mediastínicos de trayecto y calibre normales. No se observan linfonodos mediastínicos aumentados de tamaño. Esqueleto torácico sin lesiones.

Impresión:
Leve derrame pleural bilateral con discreta atelectasia bibasal. Nódulo pulmonar izquierdo, de naturaleza indeterminada.